TOMOGRAFÍA COMPUTADA DE TÓRAX

DESCRIPCIÓN DE HALLAZGOS:
Árbol traqueo-bronquial principal permeable. Pulmones adecuadamente insuflados, sin imágenes de condensación ni nódulos. No hay evidencia de neumotórax Superficies pleurales y pericardio sin alteraciones. Grandes vasos mediastínicos sin alteraciones. Linfonodos mediastínicos de tamaño normal. Corazón de tamaño normal Esqueleto torácico sin lesiones. Disminucion difusa del coficiente de atenuación hepático

IMPRESIÓN:
Examen sin hallazgos patológicos Como hallazgo incidental se observa esteatosis hepática